TOMOGRAFÍA COMPUTADA DE TÓRAX

HALLAZGOS:
Arbol traqueobronquial principal permeable. No se observan imágenes de condensación ni nódulos pulmonares. No se observa derrame pleural ni neumotórax. Aorta ascendente mide 28 mm. El tronco de la arteria pulmonar mide 24 mm. Corazón de tamaño normal. No se observa derrame pericárdico. Linfonodos mediastínicos de tamaño normal.

IMPRESIÓN:
Examen sin evidencias de compromiso intratorácico secundario.